TOMOGRAFÍA COMPUTADA DE TÓRAX

HALLAZGOS:
Aorta torácica de calibre y trayecto conservados en todos sus segmentos, con extensas placas ateromatosas parcialmente calcificadas en raíz aortica, aorta ascendente, cayado y aorta descendente, varias placas presentan superficie irregular y ulceraciones, destacando una placa hipodensa en el aspecto inferior del arco aórtico de aproximadamente 15 mm. El menor compromiso ateromatoso de la aorta está en la aorta ascendente, donde la mayoría de las placas se encuentra calcificada. Ateromatosis cálcica en vasos supraaroticos. Orígenes del tronco celíaco, arteria mesentérica superior y arterias renales permeables, sin estenosis significativa. Tronco de la arteria pulmonar de 24 mm de diámetro. Corazón de tamaño aumentado, a expensas de las aurículas, con engrosamiento difuso de la pared del ventrículo izquierdo. Extensas calcificaciones en arterias coronarias. Arterias mamarias permeables, simétricas, tiene un diámetro aproximado de 3 mm. Linfonodos mediastínicos de tamaño habitual. Superficies pleurales y pericardio sin alteraciones. Árbol traqueo-bronquial principal permeable. Sin imágenes de condensación ni nódulos sospechosos. Atelectasias subsegmentarias en los segmentos basales posteriores. Enfisema paraseptal y centrolobulillar leve. Esqueleto torácico sin lesiones infiltrativas. Bocio nodular, con crecimiento del lóbulo tiroideo izquierdo, el que se extiende al mediastino superior pasando entre la tráquea y la AC común izquierda hasta aproximadamente el nivel del arco aórtico. Pequeña hernia hiatal por deslizamiento. Nódulo renal hipodenso de 14 mm a derecha, de aspecto quístico.

IMPRESIÓN:
Ateromatosis calcica aorto-coronaria y de vasos supraaorticos, con placas de aspecto vulnerable en arco aórtico y aorta descendente. Enfisema pulmonar leve. Bocio endotorácico. Pequeña hernia hiatal.